HALLAZGOS: Árbol tráqueo-bronquial principal permeable. Pulmones adecuadamente insuflados. No se observa foco de condensación ni imágenes nodulares. Vasos mediastínicos principales de calibre conservado. Corazón de tamaño normal. No se observa derrame pleural. No se observa linfonodos mediastínicos aumentados de tamaño.
IMPRESIÓN DIAGNÓSTICA: Examen sin hallazgos sugerentes de diseminación secundaria en el tórax.